HALLAZGOS:
El hallazgo principal lo constituye una masa de 8 cm ubicada en el segmento ápico-posterior del lóbulo superior izquerdo, de densidad inhomogénea tras la inyección de contraste, la masa descrita determina oclusión de bronquio segmentario ápico-posterior el cual presenta paredes engrosadas. Extenso conglomerado de adenopatías confluentes en el hilio pulmonar izquierdo, ventana aortopulmonar y región paratraqueal inferior izquierda. En el campo pulmonar derecho hay una opacidad mal delimitada, de relleno alveolar asociado a enfisema, en segmentos posterior del lóbulo superior, superior y basal posterior del lóbulo inferior, que podría corresponder a un foco de condensación. Moderado enfisema pulmonar de distribución preferente centro lobulillar y en lóbulos superiores. Derrame pleural izquierdo de leve cuantía, sin evidente engrosamiento o realce de las hojas pleurales. Aorta y arteria pulmonar de calibre normal. Corazón de tamaño normal. Derrame pericárdico laminar. En región supraclavicular izquierda se observa un conglomerado de adenopatías confluentes que mide 5,3 x 3 cm. Segmentos visibles del hígado muestran numerosas lesiones sólidas de sustitución, hipovasculares. En forma incidental se observa una estructura vascular que se origina en el tronco venoso izquierdo y se comunica con vasos tortuosos a nivel del surco atrio-ventricular izquierdo.

IMPRESIÓN:
Lesión neoplásica broncogénica en el lóbulo superior izquierdo, conglomerados de adenopatías hiliar, mediastínica y supraclavicular izquierda y múltiples lesiones secundarias hepáticas. Leve derrame pleural izquierdo. Foco de aumento de la densidad en el segmento posterior del lóbulo superior y el lóbulo inferior derechos que puede ser de origen infeccioso. Vena cava superior izquierda persistente, las estructuras vasculares tortuosas descritas en el surco atrio-ventricular izquierdo podría indicar la presencia de una fístula coronaria.